Informe de TC de tórax

Hallazgos:
Árbol traqueobronquial principal permeable. Grandes vasos mediastínicos de calibre y trayecto habituales. En el segmento anterior del LSD (imagen 69) se identifica un nódulo sólido, con espículas que contactan y retraen la superficie pleural. Se identifican otras pequeñas opacidades irregulares en el segmento anterior del LSD (imagen 65,119, 136) ). Densidades lineales de aspecto residual en el ápice de ambos lóbulos superiores. Leve enfisema pulmonar centrolobulillar bilateral. Pequeños linfonodos hiliares bilaterales. No se observa linfonodos mediastínicos aumentados de tamaño. Corazón de tamaño normal. No se observa derrame pleural ni pericárdico. Cambios degenerativos de los discos intervertebrales cervicales bajo y lumbares. Fracturas de los arcos costales posteriores 10, 11 y 12 izquierdo, de aspecto antiguo. Lesiones de aspecto quístico en ambos lóbulos hepáticos de hasta 15 mm en el segmento VII

Impresión:
Nódulo pulmonar espiculado sospechoso del LSD. Leve enfisema pulmonar bilateral.